Informe de TC de tórax
Hallazgos: Examen técnicamente adecuado, con buena opacificación de la arteria pulmonar y sus ramas. Se observan múltiples defectos de llene compatibles con trombos ubicados en rama segmentaria del lóbulo superior derecho, subsegmentaria del lóbulo medio, rama subsegmentaria basal posterior derecha, subsegmentaria superior del lóbulo inferior izquierdo y rama subsegmentaria basal posterior izquierda. Tronco de la arteria pulmonar de 29 mm de diámetro. Leve cardiomegalia dependiente del VI, con relación VD/VI menor a 1. Grandes vasos mediastínicos sin alteraciones. Se observan algunas placas de ateroma calcificado en arco aórtico. Adenopatías hiliares y mediastínicas, algunas con centro hipodenso de hasta 12 mm. Árbol traqueo-bronquial principal permeable. Pulmones adecuadamente insuflados. Múltiples opacidades nodulares centrolobulillares en vidrio esmerilado de distribución difusa en ambos campos pulmonares, de predominio en los lóbulos superiores. Quistes pulmonares aislados, el mayor de ellos de 27 mm. ubicado en el LSI Focos de condensación periféricos y atelectasia ubicados en ambos lóbulos inferiores, lóbulo medio y língula. Leve derrame pleural bilateral de mayor cuantía a derecha. Nódulo tiroideo derecho como hallazgo incidental.
Impresión diagnóstica: Hallazgos compatibles con tromboembolismo pulmonar sin signos de sobrecarga ventricular derecha. Focos de condensación bilateral sospechosos de infartos. Derrame pleural bilateral leve. Opacidades en vidrio esmerilado centrolobulillar bilateral que sugieren como primera posibilidad una neumonitis por hipersensibilidad subaguda. Adenopatías hiliares y mediastínicas. Cardiomegalia dependiente del VI Ateromatosis cálcica de la aorta.